Hallazgos: Vía aérea principal permeable. Leve dilatación bronquial difusa. Persiste compromiso alveolar difuso en similar extensión y distribución, pero actualmente corresponde sólo a vidrio esmerilado, habiéndose resuelto los focos de condensación. Se acompaña de leve engrosamiento septal, especialmente en los lóbulos superiores. Leve enfisema pulmonar paraseptal. Bronquiolectasias aisladas en el segmento anterior del lóbulo superior izquierdo, sin cambios. Derrame pleural bilateral moderado, de similar cuantía, sin signos de organización. No se observa neumotórax. Vasos del mediastino y corazón sin cambios. Leve disminución de tamaño de las adenopatías mediastínicas. Resto sin variaciones.